Informe de TC de tórax

Antecedentes:
Ensanchamiento mediastínico. Anemia.

Hallazgos:
Tráquea y bronquios permeables. Banda atelectásicas bilaterales. Atelectasia en segmentos basales del lóbulo inferior izquierdo. No se observan nódulos sospechosos. Superficies pleurales normales. Aorta torácica y arteria pulmonar de calibre conservado. Placas de calcio en la pared aórtica y arterias coronarias. Corazón de tamaño normal. Leve cantidad líquido pericárdico. El ensanchamiento mediastínico está dado por tejido adiposo y ganglios mediastínicos aumentados de tamaño de hasta 15 mm. Circulación colateral por la pared torácica. En la estructura ósea destaca un extenso proceso lítico y esclerótico compatible con hiperparatiroidismo secundario. Fractura de la cabeza humeral derecha. Edema de pared torácica.

Impresión:
Atelectasias pulmonares bilaterales mayor a izquierda. Ganglios mediastínicos aumentados de tamaño.